TC de tórax

Hallazgos:
Árbol traqueo bronquial principal permeable. No hay focos de condensación, ni nódulos pulmonares mayores a 3 mm. Superficies pleurales y pericárdicas sin alteraciones. Grandes vasos mediastinicos de trayecto conservado. Aorta ascendente de 31 mm. Aorta descendente de 20 mm. Tronco de la arteria pulmonar 26 mm. Presenta algunas calcificaciones parietales aórticas. Corazón de tamaño normal. Linfonodos mediastínicos normales. Areas radiolúcidas óseas en algunas vertebras, sin destrucción cortical. En el cuerpo vertebral D5 se observa una imagen hipodensa con trabéculas en su interior, mide 6 mm de diámetro, compatibles con hemangiomas. Nódulo tiroideo derecho de 7 mm.

Impresión:
Ateromatosis aórtica. Alteración inespecífica de estructura ósea que se sugiere estudiar dirigidamente si clínicamente se justifica. Nódulo tiroideo derecho.